INFORME DE TC DE TÓRAX
DESCRIPCIÓN DE HALLAZGOS: Árbol traqueo bronquial principal permeable. Condensación en el lóbulo inferior izquierdo, asociado a atelectasias subsegmentarias, basales derechas y en lóbulo medio. No se observan nódulos mayores a 4 mm. Engrosamiento pleural posterior derecho. No se observa derrame pleural. Leve derrame pericárdico. Corazón de tamaño normal. Grandes vasos mediastínicos de calibre y trayecto normales. Calcificaciones parietales aórticas y coronarias. Linfonodo paratraqueal derecho calcificado y linfonodo prevertebral de 6 mm. Adenopatía retrocrural de 10 mm. Cambios degenerativos en la columna vertebral dorsal. Riñón izquierdo de densidad heterogénea. Elementos de densidad metálica. Colección para renal posterior izquierda.
IMPRESIÓN: Condensación y atelectasia del lóbulo inferior izquierdo. Atelectasias subsegmentarias bilaterales. Leve derrame pericárdico. Ateromatosis aorto iliaca y coronaria. Riñón izquierdo de densidad heterogénea y colección para renal posterior izquierda.